HALLAZGOS:
Árbol tráqueo-bronquial principal permeable. Grandes vasos mediastínicos de trayecto y calibre normal. No se visualiza defectos pericárdicos en este estudio Pulmones bien insuflados, sin sombras de condensación. Nódulo de 2 mm calcificado en segmento superior del lóbulo inferior izquierdo No se observa derrame pleural. No se observa linfonodos mediastínicos aumentados de tamaño. Corazón de tamaño normal.

IMPRESIÓN DIAGNÓSTICA:
Sin evidencias de defecto pericardico. Nódulo pulmonar calcificado de aspecto benigno